Hallazgos:
Vía aérea principal permeable. Engrosamiento difuso de paredes bronquiales. Leve enfisema pulmonar de predominio paraseptal. No se observa focos de condensación. Atelectasias subsegmentarias bibasales. No se identifica nódulos pulmonares sospechosos. No se observa derrame pleural. Engrosamientos pleurales apicales bilaterales retráctiles, de aspecto secuelar. Aorta torácica elongada y tortuosa, permeable, con placas de ateroma parcialmente calcificadas. Tronco arterial pulmonar permeable y de calibre normal. Corazón de tamaño normal. No se observa derrame pericárdico. Linfonodos mediastínicos menores de 10 mm. No se observa adenopatías axilares. Esqueleto torácico sin lesiones infiltrativas.

Impresión:
Leve enfisema pulmonar. Atelectasias bibasales. Ateromatosis aórtica.